Hallazgos:
Insuflación pulmonar adecuada. Arbol tráqueo bronquial principal permeable. Nódulo de 2 mm. de diámetro en el segmento ápico posterior del lóbulo superior izquierdo. Nódulo de 2 mm. de diámetro en el segmento anterior del lóbulo superior izquierdo. Tres nódulos en el segmento basal lateral del lobulo inferior derecho, de 3.6 mm. , de 6 mm. de diámetro y de 4 mm. Nódulo de 2 mm. de diámetro basal posterior del lóbulo inferior derecho. Nódulo de 4 mm. de diámetro en el segmento basal lateral del lóbulo inferior derecho. Nódulo de 3 mm. de diámetro en el segmento posterior del lóbulo superior derecho. Nodulo de 4 mm en el segmento basal posterior del lobulo inferior izquierdo. Nodulo de 4 mm en el segmento basal lateral del lobulo inferior izquierdo. No se observa linfonodos mediastínicos aumentados de tamaño. Cámaras cardíacas de tamaño normal. Vasos mediastinicos sin alteraciones. No se observa linfonodos mediastínicos aumentados de tamaño.

Impresión:
Pequeños nódulos pulmonares de naturaleza indeterminada.